Tomografía computada de tórax

Descripción de hallazgos:
Árbol traqueo-bronquial principal permeable. Nódulos pulmonares subsólidos sin cambios desde 2019, miden entre 2 y 4 mm. Ubicados en lóbulo superior derecho (imagen 125), adosada a la cisura derecha (imagen 131), en lóbulo medio (imagen 148) en segmento basal posterior del lóbulo inferior derecho (imágenes 182 y 218). No se observan nuevo nódulos ni imágenes de condensación. Superficies pleurales y pericardio sin alteraciones. Corazón de tamaño normal. Grandes vasos mediastínicos de trayecto y calibre normales. Reservorio de quimioterapia prepectoral derecho con extremo distal del catéter en unión cavo-atrial. No se observan adenopatías mediastinicas, hiliares, en las cadenas mamarias ni axilares. Escaso tejido tímico sin cambios. Cambios postquirúrgicos de mastectomía izquierda. Calcificación mamaria derecha sin cambios. No se observa lesiones óseas de aspecto agresivo.

Impresión diagnóstica:
Estabilidad de los pequeños nódulos pulmonares subsólidos derechos desde 2019.